Hallazgos:
Vía aérea central principal permeable. No se identifican focos de condensación ni nódulos pulmonares de aspecto sospechoso. Opacidades nodulares de morfología poligonal de entre 3 mm y 5 mm en segmentos basal lateral de ambos lóbulos inferiores, medial del lóbulo medio y adosados a la cisura izquierda, con aspecto de linfonodos intrapulmonares. Granuloma calcificado de 2 mm en lóbulo inferior derecho, benigno. Superficies pleurales y pericardio sin alteraciones. Corazón de tamaño normal. Calcificación en descendente anterior. Grandes vasos mediastínicos de calibre y trayecto conservados.Tronco arterial pulmonar de 25 mm. No se identifican adenopatías mediastínicas ni axilares. Esqueleto torácico sin lesiones de aspecto destructivo ni infiltrativa evidentes.

Impresión:
Ateromatosis de vasos coronarios.